TC DE TÓRAX

HALLAZGOS:
Árbol traqueo-bronquial principal permeable. Pulmones sin imágenes de condensación ni nódulos mayores de 5 mm. Vidrio esmerilado periférico bilateral de predominio basal, asociado a fino retículo y bronquiolectasias por tracción, sin panalización. Nódulos de 2 mm en segmento anterior del lóbulo superior derecho (imagen 97) y lateral del lóbulo medio (imagen 152). Nódulo triangular en cisura mayor izquierda de 6 mm, compatible con linfonodo intrapulmonar. (imagen 137) Mínimo enfisema pulmonar paraseptal y centrolobulillar. Superficies pleurales y pericardio sin alteraciones. Corazón de tamaño normal. Grandes vasos mediastínicos de trayecto y calibre normales. Linfonodos subaórtico de 9 mm e hiliares bilaterales de hasta 11 mm. Esqueleto torácico sin lesiones traumáticas ni infiltrativas evidentes. Pequeño nódulo tiroideo hipodenso izquierdo, de 5 mm.

IMPRESIÓN DIAGNÓSTICA:
Pequeños nódulos pulmonares derechos de naturaleza indeterminada. Enfermedad pulmonar difusa con elementos de fibrosis, sugerente de UIP. Mínimo enfisema pulmonar. Pequeñas adenopatías hiliares bilaterales, inespecíficas.